INFORME DE TC DE TÓRAX
DESCRIPCIÓN DE HALLAZGOS: Árbol traqueo-bronquial principal permeable, con algunas secreciones en la tráquea. Leve engrosamiento de la pared bronquial. No se identifica imágenes de condensación ni nódulos sospechosos. Nódulo calcificado en lóbulo medio, benigno. Patrón de atenuación en mosaico pulmonar, de predominio en lóbulos inferiores, a derecha con menor número de estructuras vasculares en las áreas hipodensas. Superficies pleurales y pericardio sin alteraciones. Corazón de tamaño normal. Grandes vasos mediastínicos de trayecto y calibre normales. Escasas placas ateromatosas calcificadas en arco aórtico y aorta descendente. Linfonodo retrotraqueal de 8 mm, inespecífico. Linfonodos calcificados paraesofágico izquierdo tras perirrenales. Esqueleto torácico sin lesiones infiltrativas evidentes. Disminución de altura esclerosis del cuerpo vertebral de C7. Espondilosis dorsal. Pequeña hernia hiatal por deslizamiento.
IMPRESIÓN: Pequeña adenopatía retrotraqueal, inespecífica. Algunos signos de bronquiolitis constrictiva. Pequeña hernia hiatal.